Informe de TC de tórax

Descripción de hallazgos:
Se observan numerosos nódulos pulmonares. Se compara con tomografía previa de junio del 2010, apreciándose estabilidad o discreta disminución de tamaño de la mayoría de los nódulos menores de 1 cm visibles en TAC previo. Sólo uno de los nódulos visibles es mayor de 1 cm, se ubica en el segmento basal lateral del lóbulo inferior derecho. Medía 14.5 mm y actualmente mide 14 mm en el eje mayor. No han aparecido nuevas lesiones pulmonares. La lesión costal ha aumentado de tamaño. Mide 8 x 4.1 cm y medía aproximadamente 7.5 x 3.5 cm. Se observa aparición de opacidades en vidrio esmerilado en ambos campos pulmonares y ha aumentado el derrame pleural bilateral, lo que posiblemente guarda relación con su síndrome nefrótico. Adenopatías mediastínicas paratraqueales, precarinales, subcarinales e hiliares. Las subcarinales que eran las de mayor tamaño en examen previo, no han variado de tamaño. Las restantes adenopatías mediastínicas no han variado significativamente de tamaño, una paratraqueal izquierda de 2.4 cm mide actualmente 2.7 cm, otra pretraqueal que medía 1.7 cm, mide 1.98 cm. Una paratraqueal derecha que medía 2.6 cm, mide 3 cm, una paratraqueal superior derecha que medía 2.18 cm, mide 2.8 cm.

Impresión:
Control de Ca renal metastásico. Se aprecia estabilidad o disminución de tamaño de la mayoría de los nódulos pulmonares metastáticos. Discreto aumento de tamaño de la lesión metastásica costal (antecedente de punción previa en el mes de junio). Discreto aumento de tamaño de algunas adenopatías mediastínicas y estabilidad de otras.